Tomografía computada de tórax

Hallazgos:
Árbol traqueo-bronquial principal permeable. Numerosos nódulos sólidos bilaterales, con compromiso de todos los lóbulos pulmonares, de distribución aleatoria, de hasta 17 mm. Atelectásias subsegmentarias bibasales, lingular y en lóbulo medio. Moderado enfisema centrolobulillar y paraseptal. No se observa neumotórax ni derrame pleural. Corazón de tamaño normal. No se observa derrame pericárdico. Dilatación del tronco de la arteria pulmonar, mide hasta 34 mm. Placas de ateroma en aorta, vasos supraaorticos y coronarias. Adenopatía mediastinica superior retrotraqueal superior de 13 mm. Masa en el espacio visceral y lecho tiroideo izquierdos con compromiso de la pared traqueal y disminución de calibre a este nivel, alcanzando un diámetro minimo de 4 mm, en un segmento de 2 cm de longitud En el esqueleto torácico no se observan lesiones óseas destructivas. Cambios degenerativos en columna dorsal.

Impresión diagnóstica:
Nódulos pulmonares bilaterales, compatibles con metástasis. Adenopatía mediastinica superior retrotraqueal. Dilatación del tronco de la arteria pulmonar. Enfisema paraseptal y centrolobulillar. Ateromatosis aortica, de vasos supraaórticos y coronarias.